INFORME DE TC DE TÓRAX
ANTECEDENTES: Control de Ca pulmonar operado en tratamiento con QT. Se dispone de examenes previos para comparar. Último de de Septiembre del 2013. HALLAGOS: Tráquea y bronquios principales permeables, con signos de lobectomía inferior izquierda, sin evidencias de proliferación en torno al muñón. Pulmones adecuadamente insuflados sin imágenes de condensación. Persisten los nódulos pulmonares descritos en examenes previos. En especial en el LSI, un nódulo en vidrio esmerilado de 6 mm, en el segmento ápico posterior. En el segmento lingular inferior un nódulo sólido de 6 mm y otro nódulo en vidrio esmerilado de 4 mm. Persiste también nódulo calcificado de 5 mm en el lóbulo superior derecho sin cambios. No se agregado nuevos nódulos pulmonares. Superficies pleurales y pericardio sin alteraciones. Corazón de tamaño normal. Grandes vasos mediastínicos de trayecto y calibre normales. No se observan linfonodos mediastínicos aumentados de tamaño. Esqueleto torácico sin lesiones.
IMPRESIÓN: Control de Ca pulmonar con presencia de nódulos pulmonares bilaterales estables.